Tomografía computada de tórax

Hallazgos:
Vía aérea principal permeable. No se observa focos de condensación ni nódulos pulmonares sospechosos. Nódulo completamente calcificado en el segmento basal posterior del lóbulo inferior izquierdo y pequeño nódulo con calcificación central en el segmento basal lateral del mismo lóbulo, benignos. No se observa derrame pleural ni pericárdico, tampoco adenopatías. Corazón de tamaño normal. Grandes vasos mediastínicos de calibre normal, con calcificaciones parietales. Sin lesiones óseas de carácter agresivo. Pequeñas calcificaciones mamarias derechas.

Impresión diagnóstica:
Ateromatosis aórtica.